Tomografía computada de tórax

Descripción de hallazgos:
Aneurisma de la aorta descendente trombosado, con un diámetro máximo de 71mm. Endoprótesis aortica de la aorta descendente, desde nivel T5-T6 a T11, permeable, con un diámetro máximo de 26 mm, sin imágenes sugerentes de trombos o extravasación de medio de contraste. Árbol tráqueo-bronquial principal permeable. Grandes vasos mediastínicos de trayecto y calibre normal. Derrame pleural bilateral moderado, mayor a derecha, asociado a condensaciones atelectasicas del lóbulo inferior derecho y segmento posterior del lobulo inferior izquierdo. Tubo de drenaje con extremo distal paravertebral derecho, a la altura de T7. el derrame derecho es hiperdenso por componente hemático y leve neumotorax asociado. No se observa linfonodos mediastínicos aumentados de tamaño. Cámaras cardiacas de tamaño normal, sin desviación de septo y con relación VD/VI menor a 1. no hay derrame pericardico. Válvula aórtica con gruesas calcificaciones. Aorta ascendente mide 3,7 cm. Troncos supraorticos permeables. Arteria pulmonar a nivel de la bifurcación de calibre normal, mide 24 mm.

Impresión:
Control de aneurisma de la aorta descendente operado, con endoprótesis aortica expandida y bien posicionada, sin filtración. Derrame pleural bilateral moderado, con caracteres de hemoneumotórax a derecha, asociado a condensaciones atelectasicas bibasales. Estenosis valvular aortica.